Descripción de hallazgos: Tráquea y bronquios principales permeables. Pulmones adecuadamente expandido, sin imágenes de condensación ni nódulos sospechosos. Pequeñas imágenes de impactación mucosa bronquial sin significado patológico. Corazón y grandes vasos mediastínicos de calibre y trayecto normales, no se demostró alteraciones de la aorta torácica, troncos supraaórticos o arteria pulmonar que sugieran vasculitis. No hay adenopatías mediastínicas. Superficie pleural normales, no hay alteraciones en pericardio.